TC de tórax
Descripción de hallazgos: En los cortes sin contraste se observa una tenue imagen hiperdensa que rodea la aorta ascendente compatible con un hematoma intramural, que alcanza hasta la aorta descendente proximal, dicha imagen ha disminuido de espesor desde el examen previo (6 mm) al actual (3 mm). Desde la aorta descendente proximal se observa un flap de disección que llega hasta las arterias ilíacas, que no era visible en estudio previo. En la aorta descendente , cara anterior, a la altura del tronco de la AP, persiste imagen de ulcera, de 6 mm de profundidad por 11 mm de extensión, leve mayor tamaño que en estudio previo. Los troncos supraaórticos se observan permeables y de calibre conservado. La arteria mesentérica superior y tronco celíaco nacen del lumen verdadero. La arteria renal izquierda nace del lumen verdadero y la derecha del lumen falso, sin embargo a este nivel se observa una comunicación entre ambos lúmenes. La aorta ascendente mide 30 mm y la aorta descendente 30 mm. Corazón de tamaño normal. Moderado derrame pericárdico de aspecto hemático con densidad de hasta 70 UH. Con espesor de 4 mm hacia anterior (7 mm en estudio previo). En el territorio vascular pulmonar se observan defectos de llene en arteria para el lóbulo inferior izquierdo y que se proyecta hacia los segmentos basales compatible con tromboembolismo. También se observa un defecto de llene de arteria para el segmento ápico-posterior del lóbulo superior izquierdo. Estos defectos no se encontraban en estudio previo. Ascenso del hemidiafragma derecho. Leve derrame pleural bilateral mayor a derecha. Atelectasia pasiva del lóbulo inferior y parte del lóbulo medio. No se observan nódulos pulmonares sospechosos. Glándula tiroides aumentada de tamaño y con algunas imágenes nodulares en su espesor.
Impresión diagnóstica: Disección clásica y ulcera de aorta descendente, hematoma intramural en la aorta ascendente (tipo A). Moderado hemopericardio. Respecto al estudio previo el hematoma de la aorta ascendente es de menor espesor, al igual que el derrame pericardico. Tromboembolismo pulmonar de reciente aparicion. Leve derrame pleural bilateral. Atelectasia pasiva en el lóbulo inferior derecho y lóbulo medio.